Informe de TC de tórax
Hallazgos: Árbol traqueo-bronquial principal permeable. No se observan imágenes de condensación. Nódulo sólido en el segmento posterior del lóbulo inferior derecho de 9 mm (imagen 117). Superficies pleurales y pericardio sin alteraciones. Corazón de tamaño normal. Los vasos mediastínicos de calibre y trayecto normales. No se observan linfonodos mediastínicos aumentados de tamaño. Esqueleto torácico sin lesiones traumáticas infiltrativas evidentes.
Impresión: Nódulo sólido en el lóbulo inferior derecho de naturaleza indeterminada.